DESCRIPCIÓN DE HALLAZGOS:
Vía aérea principal permeable. Han aumentado en extensión y densidad los focos parcheados de vidrio esmerilado de predominio periférico de ambos lóbulos inferiores, actualmente algunos de ellos son focos de condensación, especialmente en segmentos basales del lóbulo inferior izquierdo y otros tienen un patrón en empedrado más evidente. No ha aparecido derrame pleural ni neumotórax. Corazón, pericardio y grandes vasos mediastínicos de aspecto normal, No han aparecido adenopatías mediastínicas. Resto del examen sin variaciones.

IMPRESIÓN DIAGNÓSTICA:
Neumonía multifocal con patrón altamente sugerente de COVID-19, debe leve mayor extensión y densidad respecto al estudio previo